Tomografía computada de tórax

Hallazgos:
Adecuado contraste de la arteria pulmonar. Extensos defecto de llene centrales y dilatación que comprometen todas las ramas arteriales pulmonares lobares bilaterales y que se extienden a los niveles segmentarios y subsegmentarios, compatibles con trombos. Tronco de la arteria pulmonar de calibre normal, mide 24 mm. Cámaras cardíacas de tamaño conservado. No se observa derrame pericárdico. Aorta torácica de calibre normal. No se observa adenopatías mediastínicas. Derrame pleural laminar izquierdo. Glándula tiroides aumentada de tamaño, con nódulos y calcificaciones bilaterales. Vía aérea principal permeable. Foco de condensación heterogéneo, con áreas de vidrio esmerilado, que compromete la periferia de los segmentos basales posterior y lateral del lóbulo inferior izquierdo. Pequeñas opacidades subpleurales de relleno alveolar en el segmento basal lateral del lóbulo inferior derecho. No se identifica nódulos sospechosos. Esqueleto torácico sin lesiones infiltrativas. Foco de enostosis en cuerpo vertebral D5.

Impresión:
Extenso tromboembolismo pulmonar lobar bilateral de aspecto agudo, sin signos de sobrecarga ventricular derecha. Focos de condensación de lóbulos inferiores, con mayor compromiso a izquierda, compatibles con infarto - hemorragia pulmonar. Derrame pleural laminar izquierdo. Bocio nodular.